TC de tórax
Descripción de hallazgos: Árbol traqueobronquial principal permeable. Escasas secreciones traqueales. Leve engrosamiento de la vía aérea. No se observan focos de condensación ni nódulos pulmonares mayores 5 mm. Superficies pleurales normales. Grandes vasos mediastínicos trayecto y calibre habitual. Ateromatosis cálcica aórtica. Corazón de tamaño normal, sin derrame pericárdico. No se observan linfonodos mediastínicos sin aumentados de tamaño. Sin lesiones óseas de aspecto agresivo.
Impresión diagnóstica: Ateromatosis aórtica.